Informe de TC de tórax

Descripción de hallazgos:
En los tercios medio e inferior del hemitórax derecho, se observa una gran masa sólida lobulada, que impresiona extrapulmonar, de aproximadamente 12 x 10 x 16 cm, que desplaza hacia anterior el parénquima pulmonar, es de baja densidad, realza heterogéneamente con el medio de contraste, con abundante cantidad de vasos sanguíneos en su interior, no infiltra las estructuras broncovasculares pulmonares ni en la pared torácica, comprime los bronquios principales, especialmente el derecho y los tercios medio y distal del esófago, así como la arteria pulmonar derecha y la vena pulmonar inferior derecha. No es posible determinar plano de clivaje adiposo entre la masa y el tercio distal del esófago. Derrame pleural laminar a derecha. Placas pleurales nodulares con calcificaciones gruesas bilaterales, bastante simétricas, que comprometen las superficies anterolaterales y la pleura diafragmática. Vía aérea principal permeable. Dilatación bronquial cilíndrica bilateral de predominio basal. No se observa focos de condensación. Dos nódulos sólidos de a 13 mm en el segmento basal anteromedial del lóbulo inferior izquierdo (imágenes 170 y 167, serie 4). Tenue mosaico de perfusión en el pulmón derecho, inespecífico. Adenopatía de 10 mm en el ligamento pulmonar derecho. Corazón de tamaño normal. No hay presencia de derrame pericárdico. Grandes vasos mediastínicos de trayecto y calibre normales. Dilatación de arteria bronquial derecha desde el arco aórtico, mide 4 mm. Ateromatosis mixta de la aorta intratorácica. Pequeños nódulos hipodensos tiroideos bilaterales. Calcificación mamaria izquierda. Esqueleto torácico sin lesiones. En los cortes abdominales contrastados, destaca en el tercio medio del riñón derecho una lesión sólida que compromete la corteza y médula renal, de aproximadamente 47 mm, que genera discreta dilatación pieloureteral.

Impresión diagnóstica:
Gran masa sólida extrapulmonar derecha, impresiona de origen pleural, puede corresponder a un tumor fibroso pleural. Adenopatía del ligamento pulmonar derecho. Hallazgos compatibles con enfermedad pleural relacionada a asbesto. Derrame pleural laminar derecho. Bronquiectasias bilaterales. Pequeños nódulos pulmonares izquierdos de naturaleza indeterminada. Ateromatosis aórtica. Dilatación de arterias bronquiales. Pequeños nódulos tiroideos bilaterales. Masa renal derecha sólida, de aspecto neoplásico. Se sugiere estudio dirigido con TC abdominal - pelvis contrastado.